Tomografía computada de tórax

Hallazgos:
Examen técnicamente limitado por artefacto de movimiento. No se observan defectos de llene en el árbol arterial pulmonar compatibles con trombos. Tronco de la arteria pulmonar de 20 mm de diámetro. Cámaras cardiacas de tamaño conservado, con relación VD/VI < 1. Grandes vasos mediastínicos sin alteraciones. No se observan linfonodos mediastínicos aumentados de tamaño. Moderado derrame pleural izquierdo y leve derrame pleural derecho. Pericardio sin alteraciones. Tráquea y bronquios principales permeables. Atelectasias del lóbulo inferior izquierdo, de los segmentos superior, basal posterior y lateral del lóbulo inferior derecho y subsegmentarias en la língula y en ambos lóbulos superiores. Opacidades parenquimatosas de base pleural en el lóbulo superior derecho. Esqueleto torácico sin lesiones traumáticas ni infiltrativas evidentes. Tubos de drenaje en mediastino anterior y elementos de sutura metálica cervicales anteriores.

Impresión:
Examen sin signos categóricos de tromboembolismo pulmonar. Atelectasias del lóbulo inferior izquierdo, de los segmentos superior, basal posterior y lateral del lóbulo inferior derecho y subsegmentarias en la língula y en ambos lóbulos superiores. Opacidades parenquimatosas de base pleural en el lóbulo superior derecho de aspecto inespecífico. Moderado derrame pleural izquierdo. Leve derrame pleural derecho.